TC de tórax
Hallazgos: Examen técnicamente adecuado, con buena pacificación de la arteria pulmonar y sus ramas. No se observa defectos de llene en el árbol arterial pulmonar compatibles con trombos. Tronco de la arteria pulmonar mide 29 mm. Cámaras cardíacas de tamaño conservado, con relación VD/ VI menor a 1. Restantes vasos mediastínicos de calibre y trayecto normales. Ateromatosis calcificada aórtica. No se observa linfonodos mediastínicos aumentados de tamaño. Superficies pleurales y pericardio sin alteraciones. Árbol traqueo-bronquial principal permeable. Engrosamiento difuso de las paredes bronquiales. Secreciones en los bronquios fuentes. No se observa imágenes de condensación ni nódulos sospechosos. Escaso engrosamiento intersticial apical bilateral y basal izquierdo. Escaso enfisema paraseptal y centrolobulillar. Hernia diafragmática posterior lateral derecha de contenido adiposo, sin signo de complicación. Secuelas de fracturas costales bilaterales.
Impresión diagnóstica: Examen sin evidencia de tromboembolismo pulmonar. Enfisema pulmonar. Ateromatosis aórtica. Escaso engrosamiento intersticial, sin cambios respecto estudio previo.